Informe de TC de tórax

Descripción de hallazgos:
Tráquea y bronquios principales permeables. Pulmones sin imágenes de condensación ni nódulos de aspecto sospechoso. Defecto de llene suboclusivo a nivel bifurcación de arterias segmentarias lóbulo inferior izquierdo, compatible con trombosis, con extensión a ramas segmentarias basales posterior y lateral del mismo lóbulo. Pequeño foco de relleno alveolar subpleural en cuña de base pleural en el segmento lateral basal del lóbulo inferior izquierdo. Tronco de la arteria pulmonar de calibre conservado. No se observa derrame pleural. No se observa linfonodos mediastínicos aumentados de tamaño. Corazón de tamaño normal. No se observa derrame pericárdico Reservorio de quimioterapia en región pectoral izquierda con extremo distal de catéter en vena cava superior. Esqueleto torácico sin lesiones destructivas.

Impresión diagnóstica:
Examen sin evidencia de diseminación secundaria. Tromboembolismo pulmonar segmentario izquierdo de aspecto reciente, sin signos de sobrecarga ventricular derecha, con pequeño infarto pulmonar basal izquierdo en evolución.